HALLAZGOS:
Árbol tráqueo-bronquial principal permeable. Grandes vasos mediastínicos de trayecto y calibre normal. Pulmones bien insuflados, con densidades reticulares, asociado a bronquiectasias por tracción, lo que traduce áreas de fibrosis, de predominio en LSD. También destacan áreas de vidrio esmerilado en forma bilateral, zonas de hipeertransparebcia y atrapamiento aéreo. No se observa patrón en panal. No se observa nodulos pulmonares mayores de 3 mm. No se identifican focos de condensación. No se observa derrame pleural ni neumotorax. Linfonodos mediastínicos, paratraqueales, paraórticos y en ventana aortopulmonar, el de mayor tamaño mide 12 mm en su eje mayor. Cardiomegalia. No se observa derrame pericárdico.

IMPRESIÓN DIAGNÓSTICA:
Enfermedad pulmonar difusa con elementos de fibrosis, no consistente con UIP. El resto mayor compromiso de los lóbulos superiores y las áreas de hipertransparencia sugiere como primera posibilidad Neumonitis por hipersensibilidad.